TC de tórax

Descripción de hallazgos:
Tráquea y bronquios permeables, de calibre normal. Parénquima pulmonar de estructura conservada, sin focos de condensación ni nódulos mayores de 3 mm. Escasas opacidades lineales periféricas basales derechas inespecíficas. No se observa derrame pleural. Grandes vasos de trayecto y calibre conservado. Corazón de tamaño normal. Pericardio sin alteraciones. Linfonodos hiliares y mediastínicos normales. Nódulo tiroideo izquierdo de 9 mm de diámetro.

Impresión diagnóstica:
Tomografía computada de tórax sin hallazgos significativos. Nódulo tiroideo izquierdo.